Tomografía computada de tórax
Descripción de hallazgos: Árbol traqueo-bronquial principal permeable. Se mantiene sin cambios el engrosamiento pleuroparenquimatoso rodeado de tenue vidrio esmerilado en el segmento apicoposterior del LSI, se prolonga al aspecto lateral de la cisura mayor y retrae discretamente el parénquima adyacente. Sin cambios los pequeños quistes aéreos en el pulmón izquierdo. No se observa nódulos de carácter sospechoso, derrame pleural ni neumotórax. Corazón de tamaño normal, sin derrame pericárdico. Grandes vasos mediastínicos de calibre conservado. No se observan adenopatías mediastínicas. No se identifican lesiones óseas de aspecto agresivo. Leve aumento difuso de tamaño de la glándula tiroides.
Impresión: Engrosamiento pleuroparenquimatoso apical izquierdo, sin variaciones, inespecífico, no es posible descartar origen neoplásico. Bocio leve. Pequeños quistes pulmonares izquierdos sin cambios.